Hallazgos:
Árbol traqueo-bronquial principal permeable. Engrosamiento de las paredes bronquiales. Bronquiectasias apical y basal lateral derechas. Han aparecido focos de condensación-atelectasias periféricas y peribroncovasculares en el segmento posterior del LSD, lóbulos inferiores y língula. Se asocia a opacidades en vidrio esmerilado parcheadas y nodulares en los restantes segmentos. Mayor extensión de las atelectasias subsegmentarias en lóbulos inferiores. Engrosamiento septal liso de ambos lóbulos superiores. Se ha agregado leve derrame pleural bilateral, de mayor cuantía. Corazón de tamaño normal. Leve derrame pericárdico, de similar cuantía. Calcificaciones coronarias y en el plano valvular aórtico y mitral. Tronco de la arteria pulmonar dilatada, mide 35 mm de diámetro, sin cambios. Placas de ateroma aórticas calcificadas. Catéter tunelizado yugular derecho con extremo distal en aurícula derecha. Catéter izquierdo con extremo distal en vena cava superior. Adenopatía paratraqueal inferior derecha de 11 mm. Nódulos sólidos en lóbulo medio, 6 mm (imagen 123), 4 mm (imagen 131 y 143), sin cambios. Esqueleto torácico sin lesiones de aspecto agresivo. Resto sin cambios.

Impresión diagnóstica:
Aparición de engrosamiento septal y opacidades en vidrio esmerilado, con mayor extensión de las condensaciones-atelectasias bilaterales, que impresionan estar en contexto congestivo como primera posibilidad. Derrame pleural bilateral leve, de mayor cuantía. Leve derrame pericárdico, de similar cuantía. Adenopatía paratraqueal, inespecífica. Resto sin cambios significativos que consignar.